HALLAZGOS:
Traqueal permeable. Oclusión por secreciones del bronquio lobar inferior derecho. Engrosamiento difuso de las paredes bronquiales. Tubo traqueal con extremo distal en posición baja, a 13 mm de la carina. Extensos focos de condensación que comprometen los segmentos apical y posterior del lóbulo superior derecho, lóbulo medio, apicoposterior del lóbulo superior izquierdo y gran parte de los lóbulos inferiores, especialmente a derecha, varios de ellos adoptan morfología nodular. Tenue vidrio esmerilado en los lóbulos superiores. Moderado enfisema centrolobulillar bilateral de predominio derecha. Derrame pleural bilateral leve. Grandes vasos mediastínicos permeables y de calibre conservado. Corazón de tamaño levemente aumentado, sin derrame pericárdico. Calcificaciones en arterias coronarias. Linfonodo mediastínico subcarinal de 13 mm e hiliares bilaterales de hasta 17 mm a derecha. Catéteres yugulares bilaterales con extremos en vena cava superior. Sonda enteral avanzada a abdomen. Alteración difusa de la densidad ósea, con múltiples lesiones osteolíticas, fractura del cuerpo vertebral T8 con mínimo desplazamiento del muro posterior vertebral y tejido de partes blandas paravertebral bilateral; secuelas de fracturas costales bilaterales; el 11º arco costal posterior derecho está fracturado, con un componente de partes blandas asociado, así como la apófisis espinosa de T4.

IMPRESIÓN:
Neumonía multifocal bilateral. No es posible descartar infección fúngica. Signos de obstrucción por secreciones del bronquio lobar inferior derecho. Tubo traqueal en posición baja. Enfisema pulmonar moderado. Derrame pleural bilateral leve. Adenopatías hiliares bilaterales y subcarinal. Compromiso osteolítico difuso, con tejido de partes blandas y fracturas costales y vertebrales, concordante con el antecedente de mieloma. Cardiomegalia leve. Ateromatosis coronaria.